Tomografía computada de tórax
Descripción de hallazgos: Esófago dilatado, sin engrosamiento de la pared, cambios compatibles con antecedente quirúrgico. A nivel de la arteia pulmonar se logra adecuado contraste, es visible defecto de llene central de la rama lobar superior derecha compatible con trombo que se extiende a todos sus segmentos distales. Defecto de llene excéntrico de las ramas arteriales hacia segmentos basales derechos e izquierdo, que presentan aspecto de trombos estriados y con algunas zonas de estenosis. Tronco de la arteria pulmonar mide 28mm. Relación VD/VI menor a 1. Aorta de trayecto y calibre normal. Se observan placas de ateroma con algunos segmentos calcificados. Árbol tráqueo-bronquial principal permeable. Pulmones poco insuflados, sin imágenes de condensación. Opacidad lineal periférica en segmento apicoposterior del LSI de aspecto cicatricial. Nódulos pulmonares sólidos de: 5 mm en segmento anterior del LSI. 8 mm en el segmento superior del LID. 5 mm en el segmento basal anterior del LID. No se observa derrame pleural. No se observa linfonodos mediastínicos aumentados de tamaño. Corazón de tamaño normal. Engrosamiento focal pericardio anterior posiblemente determinado por leve derrame. Puente óseo entre 7º y 8º arco costal posterior izquierda, que determina engrosamiento pleural focal y cambios cicatriciales en parénquima pulmonar adyacente.
Impresión: Defectos de llene a nivel de la rama lobar superior pulmonar compatible con tromboembolismo pulmonar agudo. Las características descritas en los trombos basales pueden corresponder a tromboembolismo crónico. No se identifican signos de sobrecarga ventricular. Nódulos pulmonares de naturaleza indeterminada. Leve derrame pericárdico.